Informe de TC de tórax

Descripción de hallazgos:
Árbol traqueo-bronquial principal permeable. Bronquiectasias cilíndricas bilaterales más evidentes en lóbulos inferiores, lóbulo medio y língula. No se observan focos de condensación ni nódulos mayores de 5 mm. Retículo bilateral de distribución subpleural y de predominio basal, asociado a opacidades en vidrio esmerilado y bronquiolectasias por tracción de similar distribución. No se observa panalización. Derrame pleural bilateral leve mayor a derecha. Corazón de tamaño normal. Grandes vasos mediastínicos de trayecto y calibre normales. Linfonodos mediastínicos de hasta 11 mm. Signos de cirrosis hepática con hígado disminuido de tamaño, de contornos nodulares y con mayor amplitud de las cisuras. Líquido libre peritoneal. Barra de fijación metálica visible en el cuerpo vertebral T12.

Impresión:
Enfermedad pulmonar difusa, con patrón de probable UIP. Focos de atenuación en vidrio esmerilado que pueden tener un origen infeccioso. Bronquiectasias cilíndricas. Derrame pleural bilateral no caracterizable en este estudio sin contraste. Cirrosis hepática.